TC de tórax

Descripción de hallazgos:
Aorta torácica con ateroma leve, no complicado, sin evidencia de úlcera, disección ni hematoma mural. Medidas de la aorta: Segmento Medida (mm) Anillo valvular aórtico 23 x 29 Porción sinusal 42 Unión sino-tubular 35 Aorta ascendente proximal 44 Aorta ascendente distal 41 Arco aórtico distal 32 Istmo 27 Aorta descendente 26 En segmento visible en la aorta abdominal se aprecia acentuada ateromatosis de alto riesgo con algún grado de estenosis en segmento visible de la aorta infra renal. Tronco de la arteria pulmonar de 29 mm de diámetro, no se observa tromboembolismo central. Corazón de tamaño normal. Los electrodos del marcapasos se encuentran bien posicionados en orejuela del atrio derecho y en ventriculo derecho septal, sin evidencias de perforación. Se observa stent en arteria coronaria DA, no evaluable en este estudio. Linfonodos mediastínicos de tamaño normal. Superficies pleurales y pericardio sin alteraciones. Líquido pericárdico dentro del rango de lo fisiológico. Árbol traqueo-bronquial principal permeable. Pulmones adecuadamente insuflados, sin imágenes de condensación ni nódulos. Esqueleto torácico sin lesiones. Material de fijación posterior transpedicular L1-L2. Hemangioma en cuerpo vertebral dorsal.

Impresión:
Electrodos de marcapasos adecuadamente posicionados, sin evidencias de perforación cardiaca. Leve dilatación de la aorta ascendente Enfermedad coronaria tratada con angioplastía. Ateromatosis aórtica, con algún grado de estenosis del segmento infrarrenal.